TC de tórax
Hallazgos: Árbol traqueobronquial principal permeable. No se observa focos de condensación ni nódulos sospechosos. Superficies pleurales sin alteraciones. Corazón de tamaño normal. No se observa derrame pericárdico. Grandes vasos mediastínicos de trayecto calibre habituales. No se observa adenopatías mediastínicas, hiliares ni axilares. Tampoco hay evidencia de lesiones óseas traumáticas ni destructivas esqueleto torácico.
Impresión diagnóstica: Estudio sin evidencia de diseminación intratorácica del primario conocido.